INFORME DE TC DE TÓRAX

HALLAZGOS:
Lobectomia inferior derecha. Enfisema pulmonar centrolobulillar, mayor en las regiones medias y superiores. Nódulo de 3 mm basal derecho (imagen 95). Nódulo de 3 mm en el lóbulo superior izquierdo (imagen 53). Foco de ocupación del espacio aéreo periférico en el lóbulo medio, con leve aumento de atenuación en vidrio esmerilado adyacente. Opacidades lineales de aspecto cicatricial en el segmento posterior del lóbulo superior derecho. No se observa derrame pleural. Grandes vasos del mediastino de trayecto normal. Dilatación sacular leve en el cayado aortico con diámetro máximo de 3.7 cm. Gruesas calcificaciones parietales aórticas. Calcificaciones en arterias coronarias. Corazón de tamaño normal. pericardio sin alteraciones. Linfonodos hiliares y mediastínicos dentro de rangos normales.

IMPRESIÓN:
Cambios post quirúrgicos en el pulmón derecho. Pequeños nódulos pulmonares de naturaleza indeterminada. Foco de ocupación del espacio aéreo periférico en el lóbulo medio, que podría corresponder a una lesión inflamatoria. Se sugiere controlar. Enfisema pulmonar. Arteriosclerosis aórtica. Aneurisma sacular del cayado aórtico. Arteriosclerosis coronaria.